Tomografía computada de tórax

Antecedente clínico: CA de recto. Tráquea y bronquios principales permeables. Estructuras vasculares mediastínicas de trayecto y calibre normales. Escasas placas calcificadas en el arco aórtico. No se observa linfonodos mediastínicos aumentados de tamaño. Corazón de tamaño normal. Pericardio fino. Calcificaciones en arterias coronaria. No se identifican nódulos pulmonares. Pequeños focos de calcificación dendriforme en el lóbulo inferior derecho y algunas aisladas en el lóbulo inferior izquierdo. Fina banda atelectásica en el segmento basal posterior del lóbulo inferior izquierdo.

Impresión:
Sin evidencia de diseminación intratorácica. Ateromatosis aórtica y coronaria.